Informe de TC de tórax
Hallazgos: Masa pulmonar izquierda central hipodensa, de aproximadamente 4 ,3 cm. amputando el bronquio lingular. Extenso derrame pleural izquierdo loculado asociado a engrosamiento irregular pleural, sin cambios respecto a examen previo. Uno de los engrosamiento infiltra la cupula frénica. Se observa trazas de material hiperdenso en la superficie pleural, posiblemente secundario a pleurodesis. Burbuja aérea en la porción más apical del derrame. Foco de condensación en el lóbulo inferior izquierdo de aspecto atelectásico. No se observan linfonodos mediastínicos aumentados de tamaño. Nódulo pulmonar de 5 mm. en el segmento apical del lóbulo superior derecho sin cambios respecto a examen previo. Grandes vasos mediastínicos de calibre y trayecto normal. Ateromatosis cálcica aórtica y de arterias coronarias. No se observa derrame pleural a derecha. Hernia hiatal por deslizamiento. Fracturas consolidadas de la 10ª y 11ª arco costal a izquierdo.
Impresión: Masa pulmonar izquierda central. Extenso derrame pleural izquierdo tabicado, asociado a engrosamiento pleural, sin cambios respecto a examen previo.